TC de tórax

Hallazgos:
Árbol tráqueo bronquial permeable. Tronco de la arteria pulmonar de diámetro normal alto. Pulmones adecuadamente insuflados, sin evidencias de condensación. Nódulo en vidrio esmerilado de 4 mm., en el segmento anterior del lóbulo superior derecho, sin cambios. Nódulo de 2 mm, en el segmento apical del lóbulo superior derecho, sin cambios. Fina banda atelectásica basal izquierda. Linfonodos mediastínicos menores de 10 mm. Calcificaciones parietales aórticas. Corazón de tamaño normal. Lesión lítica expansiva, en porción anterior de la cuarta costilla derecha, compatible con lesión de estirpe condroide, sin variación significativa en comparación a examen previo, actualmente mide 35 mm. En abdomen se observan múltiples lesiones hepáticas redondeadas, de aspecto quístico, la mayor de ellas en el lóbulo derecho, de 80 mm. de diámetro mayor. Los riñones presentan múltiples adelgazamientos focales de su parénquima. Identificando en tercio medio del riñón izquierdo, lesión exofítica, redondeada, con densidad de partes blandas, la cual ha aumentado significativamente su tamaño en comparación a examen previo. Actualmente mide 60 x 48 mm. aprox. Nefrolitiasis bilateral.

Impresión:
Lesión exofítica renal izquierda, con densidad de partes blandas y crecimiento respecto a estudio previo. Se sugiere estudio dirigido con RM o TAC contrastadas. Pequeños nódulo pulmonares derechos, de aspecto indeterminado, sin cambios respecto a examen previo. Lesión costal derecha de aspecto condroide, sin variación significativa en comparación a examen previo. Múltiples lesiones hepáticas de aspecto quístico. Nefrolitiasis bilateral.